TOMOGRAFÍA COMPUTADA DE TÓRAX
DESCRIPCIÓN DE HALLAZGOS: Pulmones de volumen conservado. Densidades reticulares intralobulillares, opacidades en vidrio esmerilado, interfases irregulares y escasas bronquiolectasias por tracción. No se observa panalización. La distribución de estas alteraciones es predominantemente cortical, sin una clara gradiente en el eje cráneo caudal. El árbol traqueo bronquial principal se observa permeable. No se observa linfonodos mediastínicos aumentados de tamaño. Calcificaciones parietales en el arco aórtico. Cámaras cardíacas de tamaño dentro de rangos normales. No se observa focos de condensación. No se observa derrame pleural. Hernia hiatal.
IMPRESIÓN DIAGNÓSTICA: Enfermedad pulmonar intersticial con escasos elementos de fibrosis. La ausencia de panalización no permite precisar si corresponde a un UIP o NSIP fibrosa. Considerando el antecedente de uso de amiodarona, esto pudiera corresponder a manifestación de toxicidad. Ateromatosis cálcica aórtica.